Informe de TC de tórax
Antecedentes clínicos de tumor maligno de la mama. Radioterapia. Quimioterapia. No se dispone de exámenes previos. Hallazgos Tráquea y bronquios de calibre normal, permeables. No se identifican lesiones nodulares pulmonares ni áreas de condensación. Trazas de enfisema, opacidad reticular de distribución periférica, sin panal. No se identifican lesiones nodulares pulmonares. No evidencia derrame pleural. Casquete pleural apical derecho. Corazón de tamaño normal. Arteria pulmonar de calibre conservado de 29mm. Aorta de calibre normal, con pequeñas placas de ateroma las paredes, elongada. Tronco vasculares supraaórticos con pequeñas placas de ateroma. No se identifican adenopatías en mediastino ni axilares. Cambios postquirúrgicos de mastectomía derecha. No se identifican lesiones óseas. Hemangioma en cuerpo vertebral de T8.
Impresión: Control Ca de mama. Examen sin evidencias de diseminación secundaria al tórax. Alteración pulmonar intersticial de limitada extensión, sin caracteres de especificidad, trazas de enfisema. Leves ateromatosis aórtica y de troncos vasculares supraaórticos.